Hallazgos: Árbol tráqueo-bronquial principal permeable. Como variante anatómica se observa bronquio traqueal para el segmento apical del LSD. Grandes vasos mediastínicos de trayecto y calibre normal. Pulmones bien insuflados, sin sombras de condensación. Han disminuido de tamaño, los nódulos en vidrio esmerilado ubicados en segmento lateral del LM, midiendo 4 y 10 mm, apical del LSD, mide 6 mm. Han desaparecido los nódulos localizados en segmento apico-posterior del LSI y segmento apical del LSD. No han aparecido nuevos nódulos. No se observa derrame pleural. No se observa linfonodos mediastínicos aumentados de tamaño. Corazón de tamaño normal.
Impresión: Control aspergilosis pulmonar, con regresión de las lesiones nodulares descritas en examen previo, sin nuevas lesiones.